TC de tórax
Hallazgos: Tráquea y bronquios principales permeables. Presencia de neumomediastino. Parénquima pulmonar con reducción de volúmenes bilateral, presenta extensas imágenes en panal de abeja y bronquioloectasias por tracción de distribución periférica sin un claro gradiente. Retículo intralobulillar en los segmentos superiores. No hay presencia de condensaciones. Mínimo aumento atenuación en vidrio esmerilado en la base derecha. No se observa nódulos categóricos. No hay presencia de derrame pleural ni pericárdico. Arteria pulmonar de calibre conservado, mide 29 mm. Ateromatosis aórtica. Corazón de tamaño normal con relación VD/VI conservada. Estructuras óseas sin lesiones infiltrativas. Disminución de altura del cuerpo vertebral de T12
Impresión: Hallazgos compatibles con enfermedad difusa pulmonar fibrosante con patrón UIP, sin signos sugerentes de sobreinfección. Neumomediastino. Se sugiere controlar según evolución.